INFORME DE TC DE TÓRAX
ANTECEDENTES CLÍNICOS: Control neumonía organizada fibrótica. Neumonía por pneumocistis tratada. Comparación: Tomografía de 22 de mayo de 2019
HALLAZGOS: Tráquea y bronquios permeables. Parénquima: Se ha resuelto las opacidades de relleno alveolar y parte del vidrio esmerilado. Se ha desarrollado retículo subpleural bilateral asociado a discreto aumento de atenuación en vidrio esmerilado en estas mismas zonas y bronquiectasias por tracción de predominio basal bilateral relativamente simétrico que presenta la misma distribución que las opacidades pulmonares del estudio previo de mayo de 2019. No se han agregado otros focos de condensación, nódulos u panal. Pleural normal. Vía venosa en vena cava superior. Aorta de trayecto y calibre conservado con algunas placas cálcicas. Placas de calcio en el territorio coronario izquierdo. Arteria pulmonar de calibre normal. Corazón y lateralizado a izquierda. Leve derrame pericárdico. Linfonodos mediastínicos e hiliares de tamaño normal. Esófago sin alteraciones. Leves cambios degenerativos de columna dorsal. Pectus excavatum. Mastectomía izquierda.
IMPRESIÓN: Resolución de los focos de relleno alveolar con evolución a fibrosis de predominio basal. Leve derrame pericárdico. Aterosclerosis aórtica y coronaria. Pectus excavatum